Informe de TC de tórax

Descripción de hallazgos:
Árbol traqueobronquial principal permeable. No se observan focos de condensación pulmonares ni nódulos de aspecto sospechoso. Atelectasias segmentarias basales en lóbulos inferiores. Superficie pleural y pericardio sin alteraciones. Corazón de tamaño normal. Grandes vasos mediastínicos de trayecto calibre normal. Ateromatosis aórtica y coronaria. No se identifican linfonodos mediastínicos mayores de 10 mm. No se observan lesiones óseas de aspecto agresivo. Bocio difuso multinodular.

Impresión diagnóstica:
Atelectasias segmentarias basales en lóbulos inferiores. Ateromatosis aórtica y coronaria. Bocio difuso multinodular.